Informe de TC de tórax

Descripción de hallazgos:
Examen técnicamente adecuado, con buena opacificación de la arteria pulmonar y sus ramas. Defectos de llene parciales, rodeados de contraste que forma ángulos agudos en la arteria pulmonar izquierda con extensión hacia las ramas segmentarias para lóbulo inferior izquierdo. Otros defectos de llene parciales en la arteria pulmonar derecha con extensión hacia las ramas segmentarias del lóbulo inferior derecho. Tronco de la arteria pulmonar de 28 mm de diámetro. Cámaras cardiacas de tamaño conservado, con relación VD/VI menor a 1. Superficie pericárdica sin alteraciones. Grandes vasos mediastínicos de calibre conservados No se observan linfonodos mediastínicos aumentados de tamaño. No se observa derrame pleural. Árbol traqueo-bronquial principal permeable. No se observan focos de condensación ni nódulos sospechosos. Bandas atelectásicas en el lóbulo medio, língula y segmento basal posterior izquierdo. En el esqueleto torácico no se observan lesiones óseas traumáticas ni destructivas.

Impresión diagnóstica:
Tromboembolismo pulmonar agudo en arterias pulmonares principales derecha e izquierda, sin signos de sobrecarga ventricular.